Informe de TC de tórax
Hallazgos: Aorta torácica permeable y de calibre normal en todos sus segmentos. En este estudio no gatillado no se observa flap de disección ni hematoma intramural. Imagen hipodensa luminal en el arco proximal, sugerente de trombo. Tronco arterial pulmonar permeable y de calibre normal, sin trombos en sus ramas principales. Corazón con dilatación del VI, el que presenta adelgazamiento de la pared apical y lateral. El septum interventricular impresiona engrosado. No se observa derrame pericárdico ni trombos intracavitarios. Vena cava superior izquierda persistente drenando a vena cava inferior, casi justo a nivel de su desembocadura en la aurícula derecha, en conjunto con la desembocadura del seno coronario. La vena hepática a izquierda drena de forma independiente en aurícula derecha. No se observa vena innominada. Atelectasia parcial de los lóbulos inferiores. No se observa derrame pleural. Tampoco adenopatías. Sonda enteral avanzada a estómago. Catéter yugular derecho con extremo distal en vena cava superior. Vía aérea principal permeable. Tubo traqueal en posición baja, a 14 mm de la carina. No se observa focos de condensación. Sin lesiones óseas de carácter agresivo. Tiroides con nódulos hipodensos bilaterales.
Impresión diagnóstica: Pequeña imagen hipodensa sugerente de trombos en el arco aórtico proximal. Dilatación ventricular izquierda, con hipertrofia septal y adelgazamiento apical y lateral, que puede corresponder a secuela de infarto. Atelectasias bibasales. Tubo traqueal en posición baja. Nódulos tiroideos. Vena cava superior izquierda persistente.